INFORME DE TC DE TÓRAX

DESCRIPCIÓN DE HALLAZGOS:
Cánula de traqueostomía a 43 mm de la carina. Tráquea y bronquios principales permeables. No se aprecia imagen de condensación. Significativa disminución del derrame pleural derecho, actualmente laminar. Persiste leve derrame pleural izquierdo. También se observa disminución de las atelectasias en lóbulos inferiores. Nódulo pulmonar de 7 mm de la língula, sin variaciones significativas. No se observa derrame pericárdico. Tronco de la arteria pulmonar mide 30 mm. Restantes grandes vasos mediastínicos de calibre conservado. En este estudio no angiográfico se aprecian defectos de llene de aspecto reciente que comprometen ramas de la arteria pulmonar, localizados en rama subsegmentaria apical del lóbulo superior derecho, segmento anterior de lóbulo superior izquierdo, segmentarios del lóbulo medio y posiblemente en segmento inferior de la língula. Corazón de tamaño normal, con relación VD/VI menor a 1. Calcificación valvular aórtica y de arterias coronarias. Dilatación auricular izquierda. No se aprecia linfonodos mediastínicos aumentado de tamaño. Leve disminución de tamaño de la linfonodos axilares derechos. Sonda enteral con extremo distal infradiafragmático. Catéter venoso izquierdo con extremo distal situado en vena cava superior.

IMPRESIÓN:
Tromboembolismo pulmonar agudo segmentario-subsegmentario bilateral, sin signos de sobrecarga derecha. Leve derrame pleural izquierdo. Significativa disminución del derrame pleural derecho así como de las atelectasias basales. Resto sin cambios significativos.